Informe de TC de tórax
Descripción de hallazgos: Árbol traqueo bronquial principal permeable. No se observan focos de condensación ni nódulos de aspecto sospechoso. Pequeña imagen quística en el aspecto medial del segmento ápico posterior del lóbulo superior izquierdo. Leve enfisema centrolobulillar en los lóbulos superiores. Aorta de calibre normal, con varias placas ateromatosas cálcicas que se extienden a tronco supra-aórticos. Calcificaciones en válvula aórtica y el anillo de la mitral. Tronco de arteria pulmonar dilatado, mide 34 mm de diámetro. Se observa una gran hernia hiatal, con ascenso completo del estómago, moderadamente distendido, con contenido líquido, el cual se encuentra volvulado en forma órgano axial. La pared no es evaluable. A través de la hernia hiatal también ascienden asas de colon, de calibre normal, sin signos de complicación. Esta hernia hiatal determina atelectasia parcial del lóbulo inferior izquierdo. El volumen total de la hernia es de aproximadamente 1300 cc. No se observan linfonodos mediastínicos aumentados de tamaño. No se observa derrame pleural ni pericárdico. Cámaras cardiacas levemente aumentadas de tamaño.
Impresión: Gran hernia hiatal con vólvulo gástrico órgano axial con contenido de mesenterio y asas de colon, sin signos de complicación actual. Signos sugerentes de hipertensión pulmonar. Ateromatosis cálcica aórtica. Leve enfisema centrolobulillar.